Hallazgos:
Árbol traqueobronquial principal permeable. No se observan imágenes de condensación. Quiste aéreo de 16 mm en el segmento apical del LSD. Opacidad nodular sólida de 12 mm y bordes espiculado en segmento apicoposterior de lóbulo superior izquierdo, el cual determina retracción del parénquima y de la pleura adyacente (imagen 52). Nódulo subsólido de 4 mm en el segmento posterior del LSD (Imagen 115) y nódulo sólido de 2 mm en el segmento anterior del LSI (Imagen 88). No se aprecia derrame pleural. Pequeño defecto en el aspecto posterior del hemidiafragma izquierdo con ascenso de tejido adiposo, sin signos de complicación. Pericardio sin alteraciones. Corazón de tamaño normal. Grandes vasos mediastínicos de trayecto y calibre normales. Adenopatías axilares izquierdas con pérdida de su hilio graso habitual, con una de mayor tamaño de 16 mm medida en su eje mayor. Adenopatía subcarinal de 12 mm. Algunos linfonodos cervicales izquierdos menores de 10 mm. No se aprecia lesiones óseas traumáticas ni destructivas evidentes. Cambios degenerativos de la columna vertebral. En cortes visibles del abdomen se observan algunas lesiones hipodensas hepáticas que miden hasta 40 mm, que si bien las de mayor tamaño presentan densidad cercana al agua y podrían corresponder a quistes, existen otras de menor tamaño que no es posible caracterizar en este estudio no dirigido. Pequeña calcificación en plano glandular de la mama izquierda.

Impresión:
Nódulo pulmonar espiculado en el segmento ápico posterior del LSI, de aspecto sospechoso. Considerar dentro las posibilidades una neoplasia primaria pulmonar. Pequeños nódulos, uno subsólido en el LSD y otro sólido en el LSI, de naturaleza indeterminada. Adenopatías axilares izquierdas y subcarinal. Hernia de Bochdalek izquierda Lesiones hipodensas hepáticas.